Hallazgos:
Árbol traqueo-bronquial principal permeable. No se identifica imágenes de condensación ni nódulos pulmonares sospechosos. Extenso enfisema paraseptal sustancial, con predominio en los lóbulos superiores. Dos áreas de engrosamiento pleural focal con calcificaciones posteriores en el lóbulo superior derecho de hasta 7 mm de espesor. Resto de las superficies pleurales y pericardio sin alteraciones, no se observa derrame. Corazón de tamaño normal. Calcificación del anillo mitral y de arterias coronarias. Grandes vasos mediastínicos de calibre normal. Ateromatosis calcificada aórtica. Arteria subclavia derecha aberrante, como variante anatómica. Adenopatía axilar derecha de 10 mm, inespecífica. No se observa linfonodos mayores de 10 mm. Hernia hiatal por deslizamiento. Fracturas vertebrales dorsales medias e inferiores, con colapso del cuerpo vertebral T8, con preservación del muro posterior vertebral. Quiste renal izquierdo de 45 mm. Divertículos colónicos sin signos de complicación.

Impresión:
Extenso enfisema pulmonar bilateral. Engrosamiento pleural focal calcificado del lóbulo superior derecho, inespecífico. Acuñamientos vertebrales múltiples. Ateromatosis aortocoronaria. Hernia hiatal.